Informe de TC de tórax

Hallazgos:
Tráquea y bronquios principales permeables. Banda parenquimatosa apical izquierda cicatricial y atelectasia subsegmentaria del segmento posterior del LSI asociada a bronquiectasia cilíndrica, sin variaciones. No se han agregado nódulos pulmonares de aspecto sospechoso. No se observan imágenes de condensación. Superficies pleurales y pericardio sin alteraciones. Corazón de tamaño normal. Calcificaciones en arterias coronarias y en el plano valvular aórtico. Arteria pulmonar de calibre normal. Aorta de calibre conservado, con placas de ateroma de parcialmente calcificadas en las paredes, con algunas de superficie irregular en el segmento descendente y en el arco. No se identifican linfonodos mediastínicos ni hiliares mayores de 10 mm. Esqueleto torácico sin lesiones óseas infiltrativas ni destructivas evidentes. Cambios degenerativos de la columna dorsal. Nódulo tiroideo derecho sin cambios significativos. Reservorio de quimioterapia en región pectoral izquierda, con extremo distal del catéter en aurícula derecha.

Impresión:
Examen sin evidencias de diseminación al tórax de primario conocido. Ateromatosis aortocoronaria y de vasos supraaórticos, con algunas placas irregulares aórticas. Nódulo tiroideo derecho.